Hallazgos: Árbol traqueo-bronquial principal permeable. Patrón reticular y tenue vidrio esmerilado subpleural bilateral, mayor hacia las bases, asociado a escasas bronquielectasias por tracción y algunas imágenes quísticas subpleurales aisladas menores de 10 mm. No se observa panalización. Engrosamientos pleuroparenquimatosos apicales bilaterales, mayor a derecha, inespecíficos. Nódulo sólido poligonal, de 6 mm en el segmento superior del lóbulo inferior izquierdo y adyacente a la cisura, compatible con linfonodo intrapulmonar. No se observa nódulos sospechosos. No se observan focos de condensación, derrame pleural ni neumotórax. Superficies pleurales y pericardio sin alteraciones. Corazón de tamaño normal. Grandes vasos mediastínicos de trayecto y calibre normales. Ateromatosis cálcica del arco aórtico, vasos supraaórticos y aorta descendente. Adenopatía paratraqueal inferior derecha de 13 mm. No se observan lesiones óseas de aspecto agresivo.
Impresión diagnóstica: Enfermedad pulmonar intersticial fibrótica, con patrón de probable neumonía intersticial usual. Adenopatía paratraqueal inferior derecha. Ateromatosis aórtica.